TOMOGRAFÍA COMPUTADA DE TÓRAX
HALLAZGOS: Examen limitado por acentuada cifoescoliosis de la paciente. Tráquea permeable. Disminución de calibre y ocupación del lumen por contenido hipodenso de los bronquios para el lóbulo medio y lóbulos inferiores, asociado a condensación atelectásica de dichos segmentos. No se observa derrame pleural ni neumotórax. Vasos mediastínicos permeables, con extensas placas de ateroma calcificadas parietales aórticas. Elongación de tronco supraaórticos. La arteria pulmonar mide 33 mm a nivel del tronco. Aumento de tamaño global del corazón. Calcificaciones en arterias coronarias. Leve cantidad de líquido pericárdico. Linfonodos mediastínicos de hasta 10 mm. Sonda enteral con extremo infradiafragmático. Leve engrosamiento parietal del esófago proximal, el cual impronta la tráquea por su aspecto posterolateral izquierdo. Aumento de volumen difuso de la glándula tiroides. Imágenes nodulares hipodensas en el espesor del bazo. Imágenes hipodensas de aspecto quístico renales izquierdas. Probable colelitiasis. Hernia en la pared abdominal anterior derecha, con contenido adiposo y líquido.
IMPRESIÓN: Atelectasia del lóbulo medio y lóbulos inferiores con signos de obstrucción bronquial. Signos de hipertensión pulmonar. Cardiomegalia y leve derrame pericárdico. Ateromatosis cálcica aórtica de arterias coronarias. Severa cifoescoliosis dorsal. Bocio difuso. Nodulos quisticos esplenicos.